Informe de TC de tórax

Hallazgos:
Vía aérea central permeable. Ha disminuido la ocupación de los bronquios de lóbulos inferiores, persistiendo solo en los segmentos más distales. Focos de condensación asociados a disminución de volumen que comprometen segmentos basales de ambos lóbulos inferiores, y en menor medida la región central del lóbulo medio y língula. No hay lesiones pulmonares cavitarias. Con respecto a la tomografía precedente del 5 de diciembre el relleno alveolar ha disminuido significativamente. Persiste opacidades nodulares de predominio en lóbulos superiores. Derrame pleural bilateral de leve cuantía. Fracturas costales bilaterales en consolidación. Adenopatías axilares bilaterales. Sonda enteral con extremo distal a nivel gástrico.

Impresión diagnóstica:
Significativa disminución del relleno alveolar bilateral. Disminución de derrame pleural.